HALLAZGOS:
Vía aérea principal permeable. Leve ascenso del hemidiafragma izquierdo. No se observa imágenes de condensación. Pequeños nódulos sin cambios. En el parénquima adyacente a la arteria pulmonar se observa opacidades lineales y vidrio esmerilado que pueden ser secuelas actínicas. No se observa derrame pleural ni neumotórax. Grandes vasos mediastínicos de trayecto y calibre conservado. Corazón de tamaño normal. Persiste engrosamiento parietal del esófago en su tercio medio y distal con poca definición del tejido adiposo circundante que ha disminuido al comparar con estudio previo. Linfonodo parcialmente calcificado periesofágico de 10 mm a la altura de la vena pulmonar superior izquierda, de menor tamaño que en estudio previo. Se ha hecho evidente una adenopatía con centro hipodenso a la altura del arco aórtico. Adenopatía paratraqueal derecha de 14 mm de mayor tamaño que en estudio anterior.

IMPRESIÓN DIAGNÓSTICA:
Disminución del engrosamiento parietal del esófago. Adenopatías mediastínicas.